TC de tórax
Hallazgos: Árbol traqueo-bronquial principal permeable. Pulmones sin imágenes de condensación. Persisten nódulos de 3 mm en el lóbulo medio (imágenes 164 y 136) y de la língula (imagen 144), sin cambios según lo descrito en examen previo. No han aparecido nódulos sospechosos. Leve engrosamiento septal y tenue vidrio esmerilado en la periferia de la base pulmonar derecha, inespecífico y sin cambios. Superficies pleurales y pericardio sin alteraciones. Corazón de tamaño normal. Grandes vasos mediastínicos de trayecto y calibre conservados. Ateromatosis calcificada aórtica, de vasos supraaórticos y coronarios. No se observa linfonodos mediastínicos aumentados de tamaño. Esqueleto torácico sin lesiones traumáticas ni infiltrativas. Divertículos en colon transverso y descendente, sin signos de complicación.
Impresión: Control de nódulos pulmonares bilaterales, sin cambios. Ateromatosis aortocoronaria.